Tomografía computada de tórax

Hallazgos:
Vía aérea central permeable. Marcada disminución de volumen del lóbulo inferior derecho, con bronquiectasias agrupadas y algunos nódulos calcificados. No se observa foco de condensación ni de atenuación en vidrio esmerilado. Superficie pleural lisa. Grandes vasos mediastínicos de trayecto y calibre normales. No se observa linfonodos mediastínicos aumentados de tamaño. Corazón de tamaño normal. Pericardio fino. Para.

Impresión:
Atelectasia cicatricial del lóbulo inferior derecho, con bronquiectasias agrupadas. Sin focos sugerentes de foco neumónico actual